Hallazgos: Examen técnicamente adecuado, con buena opacificación de la arteria pulmonar y sus ramas. No se observan defectos de llene en el árbol arterial pulmonar compatibles con trombos. Tronco de la arteria pulmonar de 23 mm de diámetro. Cámaras cardiacas de tamaño conservado, con relación VD/VI < 1. Mínimo líquido pericárdico. Grandes vasos mediastínicos de trayecto calibre normales. Algunas placas de ateroma hipodensas en el arco aórtico y aorta descendente. No se observan linfonodos mediastínicos aumentados de tamaño. Árbol traqueo-bronquial principal permeable. No se observa imágenes de condensación ni nódulos sospechosos. Moderado de enfisema centrolobulillar y mínimo paraseptal, de predominio hacia lóbulos superiores. Atelectasias subsegmentarias de los segmentos posteriores de ambos lóbulos inferiores, que han aumentado de magnitud respecto a estudio previo. También se ha agregado leve derrame pleural bilateral, algo mayor a derecha No se observan lesiones óseas traumáticas ni destructivas. Espondilosis dorsal y cambios degenerativos de la columna cervical baja.
Impresión: Examen sin evidencias de tromboembolismo pulmonar. Se ha agregado leve derrame pleural bilateral, con atelectasias de segmentos basales posteriores de ambos lóbulos inferiores. Moderado enfisema pulmonar. Ateromatosis aórtica.